DESCRIPCIÓN DE HALLAZGOS: Árbol tráqueo-bronquial principal permeable. Derrame pericárdico moderado a severo cuyo contenido presenta densidad de líquido. Corazón de tamaño aumentado a expensas de las cavidades izquierdas. Las cavidades derechas son de tamaño normal. Arteria pulmonar de calibre normal. Pulmones bien insuflados. Engrosamiento de septos interlobulillares y cisural de predominio en lóbulos inferiores asociado a engrosamiento de paredes bronquiales y algunas áreas de vidrio esmerilado en LID que puede estar en contexto de congestión pulmonar. Derrame pleural bilateral leve con atelectasias adyacentes probablemente de origen pasivo. Opacidades parenquimatosas en banda de aspecto atelectásico. Linfonodos bilateral mediastínico y algunos hiliares con eje menor de hasta 9 mm. Aorta con calcificaciones parietales. Arterias coronarias calcificadas.
IMPRESIÓN: Derrame pericárdico moderado a severo, no hemático. Signos de congestión pulmonar. Cardiomegalia. Derrame pleural bilateral leve. Ateromatosis aórtica y coronaria.